Hallazgos:
Se obtiene contraste adecuado de la arteria pulmonar y sus ramas hasta nivel segmentario. Defecto de llene en rama segmentaria basal anterior del LID, compatible con trombo. Tronco de la arteria pulmonar de calibre normal. Relacion VD/VI menor a 1. Derrame pleural bilateral de moderada cuantía, asociada a fenómenos de atelectasia pasiva en el parénquima pulmonar adyacente. No se observa masas ni nodulos pulmonares sospechosos. Aorta de calibre y trayecto normal, con abundantes placas ateromatosas calcificadas. Calcificaciones en territorio de arterias coronarias. Traquea y bronquios principales permeables. No se observa linfonodos mediatinicos aumentados de tamaño. Pequeños nodulos tiroideos hipodensos

Impresión:
Tromboembolía pulmonar segmentaria, sin evidencias de sobrecarga VD. Ateromatosis calcica aórto coronaria. Derrame pleural bilateral.